Informe de TC de tórax
Hallazgos: El árbol traqueo bronquial principal se observa permeable. En ambos pulmones se observa algunas imágenes agrupadas centro lobulillares con configuración en “árbol en brote” compatibles con un cuadro infeccioso de la vía aérea pequeña. No se observa focos de condensación. Persiste un nódulo con atenuación en vidrio esmerilado en el lóbulo superior derecho de aproximadamente 9 mm. de diámetro. Han desaparecido las imágenes de trombo en ramas segmentarias del lóbulo superior derecho e inferior derecho descritas en Angiotac previo. Las estructuras vasculares mediastínicas no presentan alteraciones salgo algunas placas calcificadas en las paredes aórticas. No se observa linfonodos mediastínicos aumentados de tamaño. Cámaras cardíacas de tamaño normal. No se observa derrame pericárdico.